Tomografía computada de tórax
Hallazgos: Tráquea y bronquios principales permeables, de calibre normales. Pulmones poco insuflados, atelectasia pasiva en segmentos basales de ambos lóbulos inferiores mayor a izquierda, con algunas imágenes de impactación mucosa distal. Derrame pleural bilateral de leve cuantía. Corazón de tamaño normal. Calcificaciones de las arterias coronarias, aorta descendente y arco aórtico. Vía venosa yugular izquierda y subclavia izquierda con extremo en vena cava superior. Sonda enteral por esófago torácico con extremo distal dirigido al abdomen. Las imágenes de abdomen superior muestran signos de daño renal crónico bilateral. Escasos quistes pulmonares bilaterales, algunas imágenes de árbol en brote peribronquiales en la língula. Tenue foco en vidrio esmerilado en la región central del lóbulo superior derecho, probablemente de origen inflamatorio.
Impresión: Derrame pleural de leve cuantía bilateral, atelectasia pasiva de segmentos basales de ambos lóbulos inferiores, con algunas imágenes de impactación mucosa asociadas. Ateromatosis aorto coronaria. Tenue foco con vidrio esmerilado del lóbulo superior derecho probablemente de origen inflamatorio, escasas imágenes de bronquiolitis en la língula.